INFORME DE TC DE TÓRAX
HALLAZGOS: Árbol traqueo bronquial principal permeable. Engrosamiento bronquial bilateral, de mayor compromiso a derecha. Retículo intralobulillar asociado a escaso engrosamiento septal, de predominio periférico en el eje axial y con gradiente céfalo - caudal, asociado a bronquiectasias y bronquioelectasias por tracción, con leve respeto del parénquima de los recesos costofrénicos. Los cambios antes descritos impresionan estables con respecto al examen previo. No se identifican panalización, consolidación, ni nódulos mayores a 4 mm. Pleuras y pericardio sin alteraciones. Corazón de tamaño normal. Calcificaciones coronarias. Grandes vasos mediastínicos de trayecto y calibre conservado. Placas ateromatosas mixtas aórticas y en troncos supraaórticos. No se identifican linfonodos mayores a 10 mm en el presente estudio. No se identifican lesiones óseas destructivas. Signos de daño hepático crónico asociado a elementos de hipertensión portal.
IMPRESIÓN: Enfermedad pulmonar difusa fibrosante, con patrón de posible UIP, sin cambios significativos respecto a examen previo. Puede corresponder a una UIP o a una NSIP fibrosa. Ateromatosis aortocoronaria.